Informe de TC de tórax

Hallazgos:
Árbol traqueo-bronquial principal permeable. Disminución de volumen y bronquiectasias en el lóbulo medio, de aspecto cicatricial. Quiste pulmonar aislado de 10 mm adyacente al bronquio del lóbulo medio. No se observan imágenes de condensación, ni nódulos sospechosos. Superficies pleurales y pericardio sin alteraciones. Corazón de tamaño normal. Grandes vasos mediastínicos de trayecto y calibre normales. Mínima calcificación aórtica. No se observan linfonodos mediastínicos aumentados de tamaño. Esqueleto torácico sin lesiones traumáticas ni infiltrativas evidentes. Cambios degenerativos de la columna dorsal. Hernia hiatal. Clips quirúrgicos en lecho vesicular.

Impresión:
Atelectasia cicatricial del lóbulo medio, asociada a bronquiectasias por tracción. Hernia hiatal